Informe de TC de tórax
Descripción de hallazgos: Tubo endotraqueal con extremo distal de 41 mm de la carina. Sonda enteral con extremo distal en fondo gástrico. Árbol traqueo-bronquial principal permeable. Mucosidades en tráquea y bronquio intermedio. Engrosamiento peribronquial de bronquios segmentarios de ambos lóbulos inferiores. Áreas de vidrio esmerilado difusos, de predominio central y en segmentos posteriores, más marcado en lóbulos inferiores, asociado a algunos focos de condensación en segmento superior y basal posterior del lóbulo inferior izquierdo. No se observan hallazgos de edema intersticial. Superficies pleurales sin alteraciones. Corazón de tamaño aumentado a expensas de cámaras izquierdas. Pericardio sin alteraciones. Ateromatosis coronaria. Dispositivo en región torácica superior izquierda, con coils de desfibrilación en vena cava superior y VD, y extremos distales de los electrodos en aurícula y ventrículo derechos. Grandes vasos mediastínicos de trayecto conservado. El tronco de la arteria pulmonar se encuentra dilatado, mide 36 mm. Placas calcificadas en aorta descendente. Linfonodos mediastínicos prominentes. No observo adenopatías mediastínicas, hiliares ni axilares. No identifico lesiones óseas de aspecto agresivo. Espondilosis multisegmentaria.
Impresión diagnóstica: Extensas opacidades en vidrio esmerilado bilaterales que sugiere una injuria pulmonar aguda. Las opacidades son más densas y confluentes en la base izquierda, lo que podría estar relacionado con aspiración o un compromiso infeccioso a este nivel. Cardiomegalia. Arteria pulmonar dilatada. Ateromatosis aortocoronaria.